Descripción de hallazgos: Examen limitado por falta de inspiración y movimiento durante la adquisición. Arbol tráqueo bronquial principal permeable. Condensaciones bibasales mayor a izquierda de aspecto atelectásico asociado a leve derrame pleural bilateral mayor a izquierda. En el segmento ápico posterior del lóbulo superior izquierdo se evidencia dos lesiones nodulares de 6 y 4 mm. No se evidencia signos de neumotórax. Grandes vasos mediastínicos de calibre y trayecto conservado, con placas de ateroma calcificado a nivel de aorta. Cavidades cardíacas de adecuada amplitud con calcificaciones en el anillo de válvula mitral y aórtica. Se evidencian algunas calcificaciones en arterias coronarias. Leve a moderado derrame pericárdico. Osteopenia difusa con aplastamiento vertebral de T5 hasta T10 y de L1. Pequeños nódulos de aspecto indeterminado en glándula tiroides el mayor de 5 mm. en el lóbulo derecho. No se evidencian adenopatías mediastínicas.
Impresión: Derrame pleural bilateral mayor a izquierda asociado a atelectasias bibasales. Dos nódulos en lóbulo superior izquierdo de aspecto indeterminado. Derrame pericárdico de leve-moderada cuantía. Ateromatosis cálcica aórtica y coronaria. Calcificación de anillos valvulares aórtico y mitral. Aplastamientos vertebrales torácicos multisegmentarios. Nódulos tiroídeos de aspecto indeterminado.